TC de tórax
Descripción de hallazgos: Árbol traqueo-bronquial principal permeable. No observo imágenes de condensación, ni nódulos mayores de 5 mm. Superficie pleural y pericardio sin alteraciones. Corazón de tamaño normal. Grandes vasos mediastínicos de trayecto y calibre conservado. Ateromatosis del arco aórtico. No se observan linfonodos mediastínicos aumentados de tamaño. No se observan lesiones óseas destructivas. Pequeña hernia hiatal por deslizamiento. Hallazgos: Examen sin evidencia de diseminación de primario conocido.